TC de tórax

Hallazgos:
Árbol tráqueo-bronquial principal permeable. En el segmento lateral del lóbulo medio persiste en nódulo en vidrio esmerilado (imagen 118) de 6 mm, descrito en el examen previo, sin cambios significativos. Escaso enfisema centrolobulillar. Atelectasia subsegmentaria en el lóbulo inferior izquierdo. Engrosamiento septal en ambos segmentos mediales de los lóbulos inferiores mayor a izquierda, que impresiona corresponder posiblemente a cambios post actínicos. Corazón de tamaño normal. No se observa derrame pleural ni pericárdico. Linfonodo hiliar derecho de similar tamaño (10 mm) en relación a tomografía computada previa. Linfonodos mediastínicos y resto de hiliares menores de 10 mm en su eje menor. Esqueleto torácico sin lesiones infiltrativas ni traumáticas evidentes. Reservorio subcutáneo en región pectoral izquierda con catéter con extremo distal en aurícula derecha.

Impresión diagnóstica:
Nódulo en vidrio esmerilado derecho sin cambios significativos respecto al examen previo. Cambios post actínicos según lo descrito. Linfonodo hiliar derecho estable entre controles.